DESCRIPCIÓN DE HALLAZGOS: El derrame pleural derecho ha aumentado significativamente, es moderado, presenta varios lóculos, especialmente en el segmento superior del lóbulo inferior. Atelectasia parcial de lóbulos inferiores. Leve derrame pleural izquierdo. No han aparecido focos de condensación. Se ha retirado la sonda enteral. Grandes vasos mediastínicos permeables. Dilatación del tronco arteria pulmonar, mide 31 mm. Corazón y catéteres centrales sin cambios. Esqueleto sin variaciones. No se observaron adenopatías. Nódulos tiroideos bilaterales.
IMPRESIÓN: Derrame pleural derecho moderado loculado. Leve derrame pleural izquierdo. Dilatación de la arteria pulmonar. Nódulos tiroideos.